TOMOGRAFÍA COMPUTADA DE TÓRAX
DESCRIPCIÓN DE HALLAZGOS: Artefactos metálicos cervicales lo que limita la evaluación. En este contexto se observa: Marcapasos adyacente a la clavícula izquierda con electrodos con extremos en ventrículo derecho y aurícula derecha. Prótesis de hombro inversa derecha. Árbol traqueobronquial principal permeable. Engrosamiento difuso de las paredes bronquiales. Bronquiectasias cilíndricas que alcanzan hasta la periferia pulmonar y atelectasia del segmento anterior del lóbulo superior derecho. Múltiples focos de condensación y de vidrio esmerilado con patrón en empedrado de predominio peribroncovascular bilateral, más condensante y confluente en el segmento superior del LID. Bandas atelectásicas bibasales. Engrosamiento de los septos interlobulillares contorno liso, más evidente en las regiones apicales y basales de ambos pulmones. Derrame pleural bilateral moderado mayor a derecha. No se aprecia neumotórax. Corazón aumentado de tamaño a expensas de las cavidades izquierdas. Calcificación de vasos coronarios, de la válvula mitral y del anillo de la válvula aórtica. Aorta torácica de trayecto y calibre conservado. Extensa ateromatosis mixta del arco aórtico, de la aorta descendente y de vasos supraaórticos. Leve dilatación de la arteria pulmonar, mide 31 mm. No se observa linfonodos mediastínicos aumentados de tamaño. Esqueleto torácico sin lesiones infiltrativas. Fracturas antiguas de los arcos costales anteriores izquierdos 4, 5, 6 y 7. Fractura por aplastamiento cuerpo vertebral de T12
IMPRESIÓN: Hallazgos compatibles con edema pulmonar. El foco de condensación descrito en el lóbulo inferior derecho puede estar en el mismo contexto del edema o corresponder a un foco infeccioso. Moderado derrame pleural bilateral, mayor a derecha. Cardiomegalia. Extensa ateromatosis aortocoronaria.